TC DE TÓRAX
HALLAZGOS: Árbol traqueo bronquial principal permeable. Campos pulmonares sin imágenes de condensación. Persisten nódulos pulmonares de menos de 4 mm del segmento superior del lóbulo inferior derecho, anterior del lóbulo superior derecho y basal lateral del izquierdo, sin cambios significativos con respecto a examen previo. Los nódulos en vidrio esmerilado descritos en ambos lóbulos inferiores en exámenes previos, se han hecho algo más tenues, con desaparición de algunos del lóbulo inferior izquierdo. No se observa derrame pleural. Vasos mediastínicos de calibre normal. Corazón de tamaño normal. No se observan linfonodos mediastínicos mayores de 10 mm. Glándula tiroides aumentada de tamaño, con múltiples nódulos hipodensos, el mayor de ellos de 11 mm en el lóbulo izquierdo, de leve menor tamaño que en examen previo. Reservorio de quimioterapia en la pared torácica anterior izquierda, con catéter venoso subclavio con extremo distal en vena cava superior. Esqueleto óseo torácico sin lesiones.
IMPRESIÓN DIAGNÓSTICA: Control de cáncer de ovario, con disminución de algunos de los nódulos en vidrio esmerilado, según lo descrito. Bocio multinodular.